Informe de TC de tórax

Descripción de hallazgos:
Tráquea y bronquios principales permeables. No hay evidencias de condensación ni nódulos pulmonares sospechosos. Superficies pericárdicas y pleurales sin alteraciones. No se observa derrame pleural. Grandes vasos mediastínicos de calibre y trayecto conservado. No se observan linfonodos mediastínicos ni hiliares aumentados de tamaño. Corazón de tamaño normal. Catéter de reservorio en pared torácica anterior izquierda con extremo en vena cava superior. Esqueleto óseo sin alteraciones.

Impresión diagnóstica:
Examen sin hallazgos patológicos.